Tomografía computada de tórax
Descripción de hallazgos: Arbol traqueobronquial principal permable. Pulmones adecuadamente insuflados. Cicatriz retráctil en la base pulmonar izquierda con atelectasia adyacente. No se observan focos de consolidación. Nódulo pulmonar sólido de 7 mm (imagen 157) en el segmento superior del lóbulo inferior derecho, con características de linfonodo típico. Nódulo solido triangular de 8 mm (imagen 173) en el segmento superior del lóbulo inferior izquierdo, adyacente a un vaso, con características de linfonodo. Pericardio sin alteraciones. Corazón de tamaño normal. Grandes vasos mediastínicos de trayecto y calibre conservados, el tronco de la arteria pulmonar mide 23 mm. No se observan linfonodos mediastínicos aumentados de tamaño. Ausencia de segmento anterior del sexto arco costal anterior, probablemente por cirugía antigua. No se observan otras lesiones de aspecto traumático ni sustitutivo en el esqueleto óseo torácico.
Impresión diagnóstica: No se observan recidivas torácicas de tumor costal. Ausencia de fragmento de sexto arco costal anterior por cirugía antigua. Cicatrices pulmonares en las bases mayor a izquierda. Nódulos pulmonares con características de linfonodo